TC de tórax

Hallazgos:
Árbol traqueo bronquial principal permeable. Pulmones adecuadamente insuflados, sin imágenes de condensación ni nódulos sospechosos. Bronquiectasias cilíndricas en el segmentos basal posterior del LID. Densidades lineales de aspecto residual en segmento posterior del lóbulo superior derecho y segmentos basales de lóbulos inferiores. Superficies pleurales y pericardio sin alteraciones. Disminución del calibre de la vena yugular interna izquierda y tronco braquiocefálico izquierdo, asociado a circulación colateral; sin cambios respecto a examen previo. Reservorio de quimioterapia hemitorax izquierdo con catéter venoso subclavio izquierdo y extremo distal en vena cava superior. Aorta y arteria pulmonar de calibre y trayecto normales. Placas de ateromas calcificadas en arco aórtico. Corazón de tamaño normal. Linfonodos mediastínicos de morfología y tamaño conservado. Cambios post quirúrgicos de esófago distal con herniación a nivel de la unión esófago gástrica. Espondilosis de columna dorsal.

Impresión diagnóstica:
Examen negativo para nódulos mayores a 4 mm. No se observan evidencias actuales de diseminación. Densidades lineales de aspecto residual en lóbulo superior derecho y lóbulos inferiores, sin cambios respecto a examen previo. Hernia Hiatal. Ateromatosis aórtica.